TC de tórax

Descripción de hallazgos:
Examen con adecuada visualización de contraste a nivel de arteria pulmonar y sus ramas subsegmentarias. No se observan defectos de llene endoluminal en el arbol pulmonar compatibles con trombos. El tronco de la arteria pulmonar mide 27 mm. Hipertrofia de pared ventricular izquierda. Aurícula izquierda aumentada de tamaño. Superficies pleurales y pericárdicas sin alteraciones. Grandes vasos mediastínicos de calibre y trayectos normales. Foco de condensación y vidrio esmerilado nodulares en LSD (img. 110) de 12 y 10 mm de diámetro respectivamente. Linfonodo cervical derecho de 15 mm. Linfonodo subcarinal de 14 mm. Esqueleto torácico sin alteraciones destructivas.

Impresión:
Examen sin evidencias de tromboembolismo pulmonar. Crecimiento de cavidades cardiacas izquierdas. Focos nodulares en LSD posiblemente inflamatorios, se sugiere controlar.